HALLAZGOS:
Vía aérea central permeable. Engrosamiento bilateral de las paredes bronquiales. Extenso enfisema paraseptal y centrolobulillar pulmonar bilateral e imágenes quísticas en los lóbulos inferiores. No se observa focos de condensación. Opacidades reticulares periféricas en lóbulos inferiores, asociadas a algunas bronquiolectasias por tracción y atelectasia redonda en el lóbulo inferior izquierdo. Derrame pleural laminar izquierdo e imágenes lineales pleurales de densidad calcica, Aumento de calibre de aorta ascendente hasta 42 mm. Corazón de tamaño normal. Linfonodos mediastínicos paratraqueales inferiores, subcarinales, periesofágicos y retrocrurales de hasta 12 mm. Hernia hiatal por deslizamiento. Catéter venoso derecho con extremo en aurícula derecha.

IMPRESIÓN:
Extenso enfisema pulmonar. Signos de enfermedad pulmonar difusa con fibrosis. Derrame pleural laminar, calcificaciones pleurales y atelectasia redonda. De no existir antecedente de pleurodesis, posiblemente corresponde a manifestación de exposición a asbesto. Dilatación de aorta ascendente. Linfonodos mediastínicos levemente aumentados de tamaño.